Informe de TC de tórax
Hallazgos: Árbol traqueo-bronquial principal permeable. No se observa focos de condensación ni nódulos sospechosos. Superficies pleurales y pericárdicas sin alteraciones. Corazón de tamaño normal. Grandes vasos mediastinicos de calibre y trayecto conservados. No se observa linfonodos mediastinicos aumentados de tamaño. Leve aumento de tamaño de linfonodos axilares bilaterales. Silueta cardiaca de tamaño aumentado. Esqueleto torácico sin lesiones óseas infiltrativas ni traumáticas.
Impresión: Pequeñas adenopatías axilares.